TC de tórax

Hallazgos:
En el segmento ápico-posterior izquierdo se identifica un nódulo sólido de 9 mm. En el segmento basal lateral del lóbulo inferior derecho se identifica un nódulo sólido de 7 mm. Nódulo basal lateral izquierdo de 3 mm. En el segmento basal medial del lóbulo inferior derecho se identifica un cuerpo extraño. No se observa condensación. Bronquio dilatado relleno con secreciones en el LII. Tenue patrón en mosaico del parénquima que puede corresponder a cambios obstructivos de la vía aérea. Corazón de tamaño normal. Pericardio sin alteraciones. Leve dilatación del tronco de la arteria pulmonar, mide 28 mm. Leve dilatación de la aorta ascendente, mide 43 mm. Se observan placas de ateroma calcificadas en aorta y ramas supraaórticas. No se identifican linfonodos mediastínicos aumentados de tamaño. Esqueleto óseo sin lesiones destructivas. Lesión sólida cortical renal derecha que mide 3.4 x 2.7 cm . con extensión a la pelvis renal. Bocio leve.

Impresión diagnóstica:
Nódulos sólidos pulmonares bilaterales de naturaleza indeterminada. Leve dilatación de la aorta ascendente. Ateroesclerosis de aorta y ramas principales.